TC de tórax
Hallazgos: Árbol traqueo-bronquial principal permeable. Tubo traqueal con extremo distal a 42 mm de la carina. Secreciones en la carina y bronquio fuente izquierdo. Opacidades de relleno alveolar y vidrio esmerilado de distribución parcheada centrales y periféricas que compromete los lóbulos superiores y lóbulo medio. Atelectasias parcial de los lóbulos inferiores. Enfisema paraseptal leve en los lóbulos superiores. Leve derrame pleural bilateral. Corazón de tamaño normal. No se observa derrame pericárdico. Grandes vasos mediastínicos de trayecto y calibre normales. Placas de ateroma parcialmente calcificadas aórticas y en troncos supraaórticos. Catéter venoso subclavio derecho con extremo distal en vena cava superior. No se observa linfonodos mediastínicos aumentados de tamaño. Esqueleto torácico sin lesiones traumáticas destructivas. Sonda enteral avanzada a estómago.
Impresión diagnóstica: Compromiso alveolar bilateral de aspecto inflamatorio. Leve derrame pleural bilateral. Leve enfisema pulmonar. Ateromatosis de la aorta.